TC de tórax
Hallazgos: Árbol tráqueo-bronquial principal permeable. Grandes vasos mediastínicos de trayecto y calibre normal. Pulmones bien insuflados, sin imágenes de condensación. Actualmente se observa una opacidad triangular en la cisura menor sin significado patológico. No se observan nódulos propiamente tales en este estudio. No se observa derrame pleural. No se observa linfonodos mediastínicos aumentados de tamaño. Corazón de tamaño normal.
Impresión diagnóstica: Opacidad triangular en la cisura menor sin significado patológico actual.